Informe de TC de tórax
Antecedentes: Neoplasia renal. Control. Se compara con tomografía del 31 de agosto de 2019.
Hallazgos: Vía aérea permeable. No se observan focos de condensación o nódulos sospechosos. Banda atelectásicas subsegmentarias bilaterales. Pleura normal. Aorta de trayecto y calibre conservado. Aterosclerosis aórtica y coronaria. Leve aumento calibre de la arteria pulmonar, mide 31 mm. Corazón normal. Linfonodos hiliares y mediastínicos de tamaño normal. Esófago de grosor conservado. Estructura ósea sin lesiones destructivas o infiltrativas. Bocio nodular.
Impresión: Examen sin evidencia de diseminación en el tórax.